TOMOGRAFÍA COMPUTADA DE TÓRAX
HALLAZGOS: Tráquea y bronquios principales permeables. Nódulo sólido de 2 mm localizado en el segmento anterior del lóbulo superior izquierdo. (Imagen 124). No se identifican otros nódulos ni focos de condensación en el parénquima pulmonar. No se identifica derrame pleural. Pericardio sin alteraciones. Corazón de tamaño normal. Grandes vasos mediastínicos permeables y de calibre conservado. No se identifican linfonodos mediastínicos mayores de 10 mm. Cambios degenerativos de la columna dorsal. No se identifican lesiones óseas traumáticas ni destructivas.
IMPRESIÓN: Nódulo pulmonar de naturaleza indeterminada.